TC de tórax

Hallazgos:
Árbol traqueo-bronquial principal permeable. Atelectasias subsegmentarias basales posteriores derechas. No se observan imágenes de condensación Finas opacidades reticulares bilaterales periféricas y algunos engrosamientos septales, asociado a escasas bronquiolectasias por tracción en los segmentos basales de ambos lóbulos inferiores, más acentuado a izquierda. Sin panalización Persisten 2 nódulos pulmonares sólidos, uno de ellos en el segmento anterior del lóbulo posterior derecho de 4 mm (serie 1, imagen 125) y otro de 3 mm, en el segmento ápico posterior del lóbulo superior izquierdo (serie 1, imagen 102). No han aparecido nuevos nódulos pulmonares. No se observa derrame pleural ni derrame pericárdico. Corazón de tamaño normal. Grandes vasos mediastínicos de trayecto y calibre conservados. Adenopatía retrocrural derecha de 12 mm, no presente en examen previo. Esclerosis del cuerpo vertebral T11, con erosión y disminución de altura de su plataforma superior, asociada a tejido con densidad de partes blandas paravertebral derecho y prevertebral, significativamente mayor que en examen previo. Reservorio de quimioterapia sobre el músculo pectoral mayor derecho, con extremo distal del catéter en aurícula derecha.

Impresión diagnóstica:
Pequeños nódulos pulmonares bilaterales, de aspecto indeterminado, estables en número y tamaño. Adenopatía retrocrural derecha, no evidente en examen previo. Esclerosis y disminución de altura del cuerpo vertebral T11, con masa de partes blandas asociada, significativamente mayor que en examen previo, de aspecto secundario.